Hallazgos: Árbol tráqueo bronquial principal permeable. Pequeño traqueocele póstero lateral derecho. No se observan focos de condensación. Pequeño nódulo de 2 mm peri cisura mayor derecha (Imagen 126) de 2 mm. Nódulo de 3 mm en el lóbulo inferior izquierdo (imagen 218). No se observan otros nódulos pulmonares. No se observa derrame pleural. Superficie pleural sin alteraciones. Corazón de tamaño normal. No se observa derrame pericárdico. Grandes vasos mediastínicos de calibre y trayecto normales. No se observan linfonodos mediastínicos aumentados de tamaño. Esqueleto torácico sin lesiones traumáticas ni infiltrativas evidentes.
Impresión: Pequeños nódulos pulmonares de naturaleza indeterminada.